Informe de TC de tórax
Hallazgos: Tráquea y bronquios principales permeables. Pulmones sin imágenes de condensación ni nódulos sospechosos. Superficies pleurales y pericardio sin alteraciones. Corazón de tamaño normal. Ateromatosis calcificada de arterias coronarias. Grandes vasos mediastínicos de trayecto y calibre normales. Ateromatosis calcificada en arco aórtico, aorta descendente y subclavia derecha. En la porción tubular de la aorta ascendente no se observan placas cálcicas. No se observan linfonodos mediastínicos mayores de 10 mm. Esqueleto torácico sin lesiones traumáticas ni de aspecto agresivo. Esteatosis hepática.
Impresión: Ateromatosis aórtica y coronaria.